TC DE TÓRAX

HALLAZGOS:
Árbol traqueo-bronquial principal permeable. Pulmones adecuadamente insuflados, sin imágenes de condensación ni nódulos sospechosos. Tenues áreas de atenuación en vidrio esmerilado y retículo periféricas lóbulo inferior derecho, similar en el estudio previo y que impresionan de residuales. Atelectasias subsegmentaria sen el lóbulo inferior derecho, sin cambios. Mínimo enfisema paraseptal apical bilateral sin cambios. Superficies pleurales lisas, no se observa derrame pleural. Corazón aumentado de tamaño. No se observa derrame pericárdico. Grandes vasos mediastínicos permeables. Ateromatosis aórtica, coronaria y de vasos supraaórticos, con algunas placas ulceradas en aorta descendente. . No se observan linfonodos mediastínicos aumentados de tamaño. Esqueleto torácico sin evidencia de lesiones traumáticas ni destructivas, con cambios degenerativos multisegmentarios. Reservorio de quimioterapia en región pectoral derecha con catéter con extremo distal en vena cava superior. Hernia diafragmática posterior izquierda con contenido adiposo, sin cambios.

IMPRESIÓN:
Mínimo enfisema pulmonar . Cardiomegalia. Ateromatosis cálcica aortocoronaria.